Informe de TC de tórax
Hallazgos: Árbol traqueo-bronquial principal permeable. No se observan imágenes de condensación ni nódulos mayores de 4 mm. Superficies pleurales y pericardio sin alteraciones. Corazón de tamaño normal. Grandes vasos mediastínicos de trayecto y calibre normales. No se observan linfonodos mediastínicos aumentados de tamaño. Esqueleto torácico sin lesiones traumáticas ni infiltrativas evidentes. Leve rotación del cuerpo esternal a derecha. Asimetría de pared torácica anterior por solevantamiento de cartílagos costales izquierdos.
Impresión: Asimetría de pared torácica anterior de aspecto constitucional.